TC DE TÓRAX
DESCRIPCIÓN DE HALLAZGOS: Vía aérea central permeable. En el origen del bronquio segmentario apical del lóbulo superior derecho se observa ocupación del lumen, con impactación mucosa y dilatación de bronquios hacia distal. Nódulo solido delimitado de 5 mm en lóbulo superior izquierdo (imagen 113). Trazas de enfisema. Opacidad hipo ventilatoria basal bilateral. Reservorio en pared torácica superior derecha, con extremo de catéter en vena cava superior. No observo adenopatías hiliares ni mediastínicas. Aumento de tamaño difuso de la glándula tiroides. No hay derrame pleural ni pericárdico. No se demostró lesión ósea destructiva.
IMPRESIÓN: Imagen sugerente de una lesión endobronquial en lóbulo superior derecho, con impactación mucosa distal. Nódulo pulmonar de naturaleza indeterminada. Bocio difuso. Leve enfisema pulmonar.